Informe de TC de tórax

Hallazgos:
Tráquea y bronquios fuentes permeables. Grandes vasos mediastínicos de calibre y trayecto conservado. Pulmones bien insuflados. En todo el parénquima pulmonar se observan bronquiectasias quísticas y varicosas, muchas de ellas con impactacion mucosa y algunos focos de condensación lobulillar asociados. Patrón de atenuación en mosaico con zonas hipertransparentes con vasos de menor calibre, lo que sugiere compromiso de la via aérea perifércia (bronquiolitis constrictiva). Corazón de tamaño conservado. Se observan linfonodos prevasculares, paratraqueales superiores e inferiores, paraaórticos y en ventana aortopulmonar y carina, de hasta 13 mm. Son de aspecto reactivo.

Impresión:
Bronquiectasias centrales bilaterales, muchas de ellas con signos de sobreinfección. Signos de bronquiolitis constrictiva asociada.